Tomografía computada de tórax

Descripción de hallazgos:
Árbol traqueo-bronquial principal permeable. Disminución de volumen de hemicampo pulmonar derecho, secundario a engrosamiento pleural derecho concéntrico, nodular, con compromiso de la pleura mediastínica de hasta 27mm de grosor, y masa adyacente hacia el ápex derecho de 30mm. Múltiples nódulos sólidos de hasta 9mm en el campo pulmonar derecho, en relación con las cisuras. No se observa derrame pleural. Múltiples nódulos de hasta 20m en el tejido adiposo epipericàrdico, con dos masas paracardiacas anteriores derecha de 40 y 60mm, con aumento de la atenuación del tejido adiposo adyacente. Aumento de densidad en la superficie pleural derecha secundario a pleurodesis. Corazón de tamaño normal. Grandes vasos mediastínicos de trayecto normal. Tronco de la pulmonar mide 31mm. Aorta elongada con calcificaciones parietales. Múltiples adenopatías paratraqueales inferiores, paracardìacas, hiliares derechas, paraesofágica derecha, de hasta 20mm. Esqueleto torácico sin lesiones traumáticas ni infiltrativas evidentes. Lipoma intramuscular adyacente a escápula de aspecto lipomatoso.

Impresión diagnóstica:
Importante engrosamiento pleural derecho neoplásico, concordante con diagnóstico de referencia Numerosas adenopatías mediastínicas y masas paracardíacas derechas. Ateromatosis aórtica.